Tomografía computada de tórax
Antecedentes clínicos: Cirrosis hepática. Examen previo a trasplante.
Hallazgos: Tráquea y bronquios permeables. No se observan focos de condensación o nódulos mayores de 5 mm. Opacidad atelectásica en la base izquierda y mínima cantidad de líquido pleural. Aorta torácica de trayecto y calibre conservado. Tronco de la arteria pulmonar de calibre normal, mide 25 mm. Arterias segmentarias normales. Linfonodos mediastínicos e hiliares de tamaño normal. Extensa circulación colateral periesofágica. Estructura ósea sin lesiones. Lesión lipomatosa subcutánea de 32 mm en la región dorsal derecha.
Impresión: Opacidad atelectásica basal izquierda y mínima cantidad de líquido pleural izquierdo.